Informe de TC de tórax

Descripción de hallazgos:
Válvula aórtica bicúspide con engrosamiento y calcificación de sus valvas, con limitación de su apertura. Aorta torácica de calibre y trayecto normal. Placas de ateroma en el cayado y aorta descendente. Tronco supra aórticos permeables y de calibre conservado. Las medidas de la aorta son las siguientes: - anillo valvular: 21 mm. - Región sinusal: 36 mm. - Unión sinotubular: 26 mm. - Aorta ascendente: 35 mm. - Cayado aórtico: 25 mm. - Aorta descendente. 23 mm. Corazón de tamaño normal. No se observan trombos intracavitarios. Pericardio sin alteraciones. Calcificaciones en arterias coronarias. Circulación pulmonar conservada. Linfonodos hiliares y mediastínicos de tamaño normal. Parénquima pulmonar sin focos de condensación o nódulos mayores de 3 mm. No se observa derrame pleural. Tiroides prominente. Pectus excavatum. Fractura antigua de clavícula izquierda.

Impresión:
Válvula aórtica bicúspide con cambios degenerativos y limitación de su apertura. Arteriosclerosis aórtica y coronaria. Pectus excavatum.